TC DE TÓRAX

ANTECEDENTES:
Cáncer de recto etapa IV., quimioterapia. Se compara con exámenes previos, el último del 29-10-2019.

HALLAZGOS:
Árbol traqueobronquial principal permeable. No se observa foco de condensación. La opacidad nodular del segmento basal anterior del lóbulo inferior derecho, actualmente se muestra como un pequeño nódulo de 4 mm con áreas quísticas peribronquiales. Lo mismo ocurre con el nódulo sólido del lóbulo inferior izquierdo (imagen 164) y otro nódulo en el lóbulo medio (imagen 172), lo que impresiona corresponder a disminución del componente sólido con cavitación de los pequeños nódulos sólidos antes existentes. El resto de los nódulos no muestran cambios. No han aparecido nuevos nódulos. No se observa derrame pleural. Corazón de tamaño normal. Stent en DA. Cicatriz de infarto miocárdico del septo apical y la pared antero septal apical. Pericardio sin alteraciones. Grandes vasos mediastínicos de calibre conservado. No han aparecido adenopatías mediastínicas. Reservorio quimioterapia región pectoral derecha, con extremo distal del catéter en vena cava superior. No han aparecido lesiones destructivas evidentes en esqueleto torácico..

IMPRESIÓN:
Estabilidad de los nódulos pulmonares bilaterales, que muestran disminución del componente sólido. Puede estar en el contexto de tratamiento con quimioterapia. Resto sin nuevos hallazgos.